Tomografía computada de tórax
Hallazgos: Examen técnicamente adecuado, con buena opacificación de la arteria pulmonar y sus ramas. No se observan defectos de llene en el árbol arterial pulmonar compatibles con trombos. Tronco de la arteria pulmonar de 32 mm de diámetro, sin cambios respecto a estudio previo. Cámaras cardiacas de tamaño conservado, con relación VD/VI < 1. Grandes vasos mediastínicos de trayecto y calibre normales. Placas de ateroma parcialmente calcificadas de la aorta y vasos supraaórticos. Adenopatías paraaórtica, paratraqueal inferior derecha y subcarinal, de hasta 15 mm. Superficies pleurales y pericardio sin alteraciones. Árbol traqueo-bronquial principal permeable. Leve engrosamiento parietal bronquial difuso. Aumento de la extensión y densidad de las opacidades en vidrio esmerilado, presentando actualmente engrosamiento septal con patrón en empedrado y mayor compromiso condensante, de predominio periférico y hacia las bases, algo mayores a derecha. Quistes pulmonares aéreos bilaterales de hasta 30 mm, sin cambios. Esqueleto torácico sin lesiones infiltrativas evidentes. Fracturas consolidadas de los arcos costales anteriores 6to y 7mo a izquierda. Cambios degenerativos de la columna dorsal. Lesión de estirpe lipomatosa en el espesor de la porción inferior del músculo trapecio derecho, mide 35 x 15 mm. Nódulo tiroideo izquierdo hipodenso de 24 mm.
Impresión: Examen sin evidencias de tromboembolismo pulmonar. Leve dilatación del tronco de la arteria pulmonar, sin cambios. Aumento del compromiso pulmonar multifocal.